Hallazgos: Árbol tráqueo-bronquial principal permeable. Grandes vasos mediastínicos de trayecto y calibre normal. Pulmones bien insuflados, sin imágenes de condensación. Nódulos pulmonares solidos sin cambios en relación a estudio previo. No se observa linfonodos mediastínicos aumentados de tamaño. No se observa derrame pleural Corazón de tamaño normal.
Impresión diagnóstica: Pequeños nodulos pulmonares benignos (estables en tamaño en dos años de seguimiento).